TOMOGRAFÍA COMPUTADA DE TÓRAX

HALLAZGOS:
Árbol traqueo-bronquial principal permeable. Aumento de tamaño del nódulo pericisural derecho, actualmente mide 6 mm y es de morfología redonda (imagen 183). Ha aparecido un pequeño nódulo de 3 mm adyacente cisural. Nódulo del segmento basal lateral del lóbulo inferior izquierdo, no presenta variaciones en su tamaño, mide 5 mm (imagen 229). No han aparecido focos de condensación ni nuevos nódulos pulmonares. Engrosamiento pleural nodular bilateral de predominio en las bases y mayor a derecha, con compromiso especialmente de la pleura diafragmática, con nódulos que alcanzan los 11 mm. Superficie pericárdica sin alteraciones. Corazón de tamaño conservado. Grandes vasos mediastínicos de trayecto y calibre normal. Linfonodos paracardíacos derechos de 5 mm, paraesofágicos inferiores de hasta 9 mm y retrocrural derecho de 8 mm, que no estaban presentes en examen previo. Esqueleto torácico sin lesiones de aspecto agresivo. Foco de enostosis en cuerpo vertebral de T5, sin cambios. Tiroides aumentada de tamaño en forma difusa, sin variaciones significativas. Reservorio de quimioterapia en región pectoral izquierda con extremo distal en vena cava superior. Resto del estudio no ofrece nuevos hallazgos relevantes que consignar.

IMPRESIÓN DIAGNÓSTICA:
Aumento del tamaño del nódulo pulmonar paracisural derecho y aparición de engrosamiento pleural nodular bilateral, compatible con implantes secundarios.